Tomografía computada de tórax
Hallazgos: Vía aérea principal permeable. Se han resuelto las opacidades centrolobulillares del lóbulo superior derecho. No se observa focos de condensación. Derrame pleural bilateral leve, mayor que en examen previo. Corazón y vasos del mediastino sin cambios. No se observa adenopatías ni nuevas lesiones óseas. Signos de edema las partes blandas de la pared torácica y abdominal. Resto sin nuevos hallazgos de relevancia que consignar.